Informe de TC de tórax
Hallazgos: Árbol tráqueo-bronquial principal permeable. El tronco de la arteria pulmonar se observa dilatado (3,3 cm) Ha desaparecido el patrón micronodular pulmonar de distribución perilinfática y ha disminuido en forma significativa las áreas de compromiso reticular intralobulillar y vidrio esmerilado, persistiendo algunas imágenes periféricas de este tipo en el segmento lateral del lobulo medio y segmentos basales de los lóbulos inferiores. Persisten algunos nodulos pulmonares pequeños, pero en su mayoría han disminuido de tamaño. No se observa derrame pleural. Los linfonodos mediastínicos han disminuido significativamente de tamaño. Actualmente ninguno sobrepasa los 10 mm en el eje menor. Corazón de tamaño normal.
Impresión diagnóstica: Control de sarcoidosis, con involución de las adenopatías y del compromiso pulmonar. Dilatación del tronco de la arteria pulmonar, lo que puede traducir hipertensión pulmonar.